INFORME DE TC DE TÓRAX

DESCRIPCIÓN DE HALLAZGOS:
Tráquea y bronquios principales permeables y de calibre normal. No se observan focos de condensación pulmonar. El pequeño nódulo menor de 3 mm. descrito en el lóbulo superior derecho en el examen de diciembre 2009 no presenta variaciones de tamaño. Persiste la pequeña banda atelectásica basal izquierda y ha desaparecido la derecha. Placas pleurales calcificadas, la mayor de ellas en hemitórax derecho persiste de 2.8 x 1.4 cm. Grandes vasos de configuración y calibre normal. No se observan adenopatías mediastínicas. Corazón de tamaño normal. Pequeña hernia hiatal por deslizamiento.

IMPRESIÓN DIAGNÓSTICA:
Placas pleurales calcificadas. Pequeño nódulo pulmonar en lóbulo superior derecho de aspecto tomográfico indeterminado, estable respecto al examen de diciembre 2009. Banda lineal atelectásica basal izquierda estable. Pequeña hernia hiatal por deslizamiento.